Tomografía computada de tórax
Antecedentes clínicos: Obs. nódulos pulmonares bilaterales. Tabaquismo crónico.
Hallazgos: Árbol traqueobronquial principal permeable. Trazas de enfisema centroacinar en regiones apicales. No se observan imágenes de condensación ni nódulos pulmonares sospechosos. Superficies pleurales y pericardio sin alteraciones. Corazón de tamaño normal. Grandes vasos mediastínicos de trayecto y calibre normal. No se observan linfonodos mediastínicas aumentados de tamaño. Esqueleto torácico sin lesiones traumáticas ni destructivas.
Impresión diagnóstica: Trazos de enfisema pulmonar. Resto del estudio sin hallazgos patológicos.